Informe de TC de tórax

Descripción de hallazgos:
Árbol traqueo-bronquial principal permeable. No se observan focos de condensación ni nódulos sospechosos. Tenue retículo y áreas de vidrio esmerilado parcheado en región subpleural basal derecha. Atelectasias subsegmentarias en lóbulo medio y língula. Superficies pleurales y pericardio sin alteraciones. Corazón de tamaño normal. Calcificación del anillo de la válvula mitral. Grandes vasos mediastínicos de trayecto y calibre normales. Como variante hay origen conjunto de arteria braquiocefálica y carotídea izquierda. Marginales placas ateromatosas calcificadas en aorta y vasos supraáorticos. No se observan linfonodos mediastínicos aumentados de tamaño. Esqueleto torácico sin evidencia de lesiones traumáticas ni destructivas, con cambios degenerativos multisegmentarios e hipercifosis dorsal. Nódulo tiroideo hipodenso de 19 mm.

Impresión:
Sin evidencias de diseminación de primario conocido en el tórax. Tenues áreas de foco esmerilado basales derechas, que pueden estar en contexto inflamatorio-infeccioso. Ateromatosis aórtica y de vasos supraórticos. Calcificación de anillo mitral. Nódulo tiroideo, que se sugiere caracterizar con ecografía.